TC de tórax
Hallazgos: Árbol tráqueo-bronquial principal permeable. Bronquiectasias varicosas y quísticas en el segmento superior y posterior del lóbulo superior derecho y superior del lóbulo inferior derecho asociado a pérdida de volumen de aspecto cicatricial. Bandas parenquimatosas de aspecto cicatricial apical izquierdo. No se observan imágenes de condensación ni nódulos mayores a 4 mm. Superficies pleurales y pericardio sin alteraciones. Corazón de tamaño normal. Grandes vasos mediastínicos de calibre y trayecto conservado. No se observan linfonodos mediastínicos aumentados de tamaño. Se observa los extremos de ambas 12° costillas con leve incurvación hacia póstero-lateral, de forma simétrica, sin aumento de volumen significativo de las partes blandas adyacentes. No se observan colecciones ni masas de la pared torácica.
Impresión: Cambios cicatriciales superiores bilaterales, con bronquiectasias asociadas, mayor derecha, como secuela post infecciosa (TBC). Incurvación posterolateral de doceava costilla bilateral sin otros hallazgos asociados.